Informe de TC de tórax
Hallazgos: Árbol tráqueo bronquial principal permeable. Nódulo sólido de 9 mm. en el segmento basal lateral del lóbulo inferior derecho y nódulo apical ipsilateral de 3.5 mm, sin cambios con respecto a estudios previos. Atelectasias subsegmentarias apicales bilaterales, de aspecto cicatricial. Superficies pleurales y pericardio sin alteraciones. Corazón de tamaño normal. Grandes vasos mediastínicos de calibre y trayecto normal. Como variante anatómica se observa un origen común del tronco braquiocefálico derecho y arteria carótida común izquierda. No se observa linfonodos mediastínicos aumentados de tamaño. Esqueleto torácico sin lesiones traumáticas ni infiltrativas evidentes. Catéter de quimioterapia en región infraclavicular izquierda con extremo distal en vena cava superior.
Impresión diagnóstica: Control de nódulos pulmonares, sin cambios con respecto a estudios previos.